HALLAZGOS:
Tráquea y bronquios principales permeables. No se observan focos de condensación. Nódulo subsólido de 4 mm (imagen 226) en el segmento basal posterior del lóbulo inferior derecho, sin cambios significativos al comparar con estudios previos desde el 2015. Nódulos pericisurales derecho e izquierdo de 4 mm y otro subpleural basal izquierdo, compatibles con linfonodos (imágenes 156, 183 y 255). Nódulos calcificados benignos. Superficies pleurales y pericardio sin alteraciones. Corazón de tamaño normal. Grandes vasos mediastínicos permeables y de calibre conservado. Placas ateromatosas parcialmente calcificadas en el arco aórtico y mínimas en aorta descendente. También se aprecian leves calcificaciones en arterias subclavias. Linfonodos mediastínicos e hiliares de tamaño normal. No se identifican lesiones óseas de aspecto agresivo. Nódulos tiroideos bilaterales, el mayor en el lóbulo izquierdo de 9 mm.

IMPRESIÓN:
Estudio sin evidencia de diseminación torácica. Nódulo subsólido basal derecho, sin cambios. Leve ateromatosis aórtica y de vasos supraaórticos. Nódulos tiroideos.